Tomografía computada de tórax

Hallazgos:
Adecuado contraste de la arteria pulmonar y sus ramas. No se observa defectos de llene sugerentes de trombos. Tronco de la arteria pulmonar de calibre conservado. Corazón aumentado de tamaño en forma global, especialmente por dilatación de las aurículas, con relación VD/VI menor de 1. Calcificación valvular aórtica. Aorta torácica de calibre conservado, permeable, con calcificaciones parietales. Sonda enteral avanzada a estómago. Derrame pleural izquierdo leve y derecho moderado, con densidad de agua, sin signos de organización. Traqueal permeable. Ocupación por contenido hipodenso del bronquio fuente izquierdo y de los bronquios izquierdos, especialmente hacia el lóbulo superior. Atelectasia parcial de los lóbulos inferiores. Focos de condensación peribroncovasculares en el lóbulo superior e inferior izquierdo. Leve engrosamiento septal liso y opacidades en vidrio esmerilado en pulmón derecho, de aspecto congestivo. No se observa lesiones óseas destructivas. No se observa adenopatías. Calcificaciones pulmonares izquierdas, benignas. Cálculo calcificado en el lumen vesicular.

Impresión:
Sin evidencias de tromboembolismo pulmonar. Derrame pleural bilateral, mayor a derecha. Focos de condensación pulmonares izquierdos, que pueden ser de origen inflamatorio - Infeccioso, con signos de obstrucción bronquial por secreciones. Cardiomegalia. Ateromatosis aórtica. Colelitiasis.